TC de tórax

Descripción de hallazgos:
Tráquea y bronquios permeables. Enfisema pulmonar centro lobulillar y paraseptal mayor en el lóbulo superior. En ambos campos pulmonares se visualizan nódulos de distintos tamaños, de distribución al azar de hasta 8 mm de diámetro compatible con metástasis. En la región paravertebral derecha, en relación con el segmento medial y posterior del lóbulo inferior derecho se observa una masa de 5,6 x 6,5 cm, que capta en su periferia con el medio de contraste endovenoso y presenta un centro de menor densidad. Derrame pleural bilateral leve mayor a derecha. Grandes vasos de trayecto y conservado. Placas de ateromas calcificadas en la aorta y arterias coronarias. Corazón de tamaño normal. Ascenso gástrico retroesternal con una endo prótesis en el tercio superior. Adenopatías mediastínicas con tendencia a formar conglomerados, el mayor de los cuales se ubica en la región subcarinal y mide 5,5 x 3,9 cm aproximadamente. Estas adenopatías se extienden también en la región hiliar derecha. En el pulmón derecho se observa un aumento de densidad en vidrio esmerilado con engrosamiento peribronco vascular y septal irregular principalmente el lóbulo superior y medio, que puede corresponder a un compromiso infeccioso o manifestación de una linfangitis.. Catéter venoso con extremo en vena cava superior. Alteración de la estructura ósea de articulación esternoclavicular a izquierda con moderada proliferación ósea, hallazgo que está presente en estudio anterior.

Impresión diagnóstica:
Masa paravertebral derecha en relación al lóbulo inferior de aspecto neoplásico que debe corresponder a una recidiva local de su enfermedad de base. Nódulos pulmonares bilaterales compatibles con metástasis. Adenopatías mediastínicas con tendencia a conformar conglomerados hiliares y subcarinal. Leve derrame pleural bilateral. .Enfisema pulmonar. Las alteraciones visibles en el pulmón derecho puede corresponder a un compromiso infeccioso intercurrente o ser manifestación de una linfangitis.